Tomografía computada de tórax
Hallazgos: Tráquea y árbol bronquial principal permeable. No se observan focos de condensación. El nódulo del lóbulo superior derecho mide 3 mm (imagen 138). En el lóbulo inferior derecho se observan 3 nódulos, de 15 mm, 6 mm y 5 mm sin cambios (imágenes 184, 220 y 191), sin cambios respecto a estudio previo. No se han hecho evidentes otros nódulos. Bandas atelectásicas en ambos lóbulos inferiores y lóbulo medio. Pleura sin signos de derrame ni neumotórax. Corazón de tamaño normal. Calcificaciones coronarias. Pericardio sin alteraciones. Grandes vasos mediastínicos de trayecto conservados. El tronco de la arteria pulmonar mide 30 mm. Ateromatosis calcificada del arco aórtico, vasos supraaórticos y aorta descendente. Linfonodos mediastínicos sin cambios respecto a estudio previo, presentando discreta prominencia y algunas calcificaciones amorfas. Linfonodos axilares prominentes de forma bilateral. Esófago dilatado con leve engrosamiento parietal inferior concéntrico, con contenido líquido en su interior. Pequeña hernia hiatal por deslizamiento. Estructura ósea, espondilosis dorsal. Se mantiene hemangioma en el cuerpo vertebral de T9. No se observan lesiones óseas de aspecto agresivo. Pared torácica sin lesiones destructivas o infiltrativas.
Impresión: Nódulos pulmonares bilaterales sin cambios, respecto a estudio previo. Ateromatosis aórtica y coronaria. Aumento de calibre del tronco de la arteria pulmonar. Dilatación esofágica y leve engrosamiento parietal inferior. Hernia hiatal.